TC de tórax

Hallazgos:
Arbol tráqueo bronquial principal permeable. Importante disminución de volumen del lóbulo inferior izquierdo, con condensación parcial de segmentos basales. Nódulo calcificado en el segmento basal posterior del lóbulo inferior izquierdo. Derrame pleural izquierdo basal de escasa cuantía. Aumento de grosor y realce de las hojas pleurales izquierdas observándose algunas imágenes densas adosadas a la superficie pleural ¿pleurodesis?. Imágenes de enfisema centro lobulillar en ambos campos pulmonares. No se observa linfonodos mediastínicos aumentados de tamaño. Abundantes placas ateromatosas calcificadas parietales aórticas. Pequeño aneurisma sacular en el arco aórtico, sin variaciones con respecto a tomografía computada previa. Espondilosis dorsal. Cámaras cardíacas de tamaño normal. Abundantes placas calcificadas en arterias coronarias.